Informe de TC de tórax

Hallazgos:
Árbol traqueo-bronquial principal permeable. No se observa imágenes de condensación ni nódulos sospechosos. Pequeños nódulos subsólidos de hasta 5 mm en ambos lóbulos superiores, todos sin variaciones significativas respecto al previo. Enfisema centrolobulillar de similar cuantía, de predominio en lóbulos superiores. Superficies pleurales y pericardio sin alteraciones. Corazón de tamaño normal. Grandes vasos permeables y de calibre normal. Carótidas tortuosas. Ateromatosis cálcica de aorta, coronarias y ramas supraaórticas. Han desaparecido las adenopatías hiliares derechas, descritas en estudio previo. No se observa linfonodos mediastínicos mayores a 10 mm. Fractura antigua del arco posterior de la quinta costilla derecha conocida. No se observa otras lesiones traumáticas ni destructivas. Pequeña hernia hiatal por deslizamiento. Tiroides aumentada de tamaño, a expensas de nódulos hipodensos del lóbulo derecho, sin cambios.

Impresión:
Resolución de las adenopatías hiliares derechas. Pequeños nódulos pulmonares, estables. Enfisema pulmonar. Ateromatosis aortocoronaria. Nódulos tiroideos derechos, estables.